Hallazgos: Árbol tráqueo-bronquial principal permeable. Secreciones traqueales y discreto engrosamiento difuso de las paredes bronquiales. No se observa focos de condensación. Pulmones adecuadamente insuflados, sin imágenes de condensación ni nódulos mayores de 5 mm. Tenues opacidades nodulares en vidrio esmerilado centrolobulillares en las regiones superiores y algo más difusas en las regiones basales posteriores. No se observan signos sugerentes de atrapamiento aéreo. Superficies pleurales y pericardio sin alteraciones. Corazón de tamaño normal. Calcificaciones en arterias coronarias. Grandes vasos mediastínicos de trayecto y calibre normales. Linfonodos mediastínicos e hiliares levemente aumentados de tamaño, algunos de ellos con calcificaciones. El mayor ubicado paratraqueal derecho, mide 11 mm. Esqueleto torácico sin lesiones de carácter destructivo. Espondilosis multisegmentaria.
Impresión: Opacidades nodulares centrolobulillares en que puede estar en contexto de una todo reacción de hipersensibilidad. Por su distribución una neumoconiosis parece menos probable. Linfonodos mediastínicos e hiliares levemente aumentados de tamaño. Ateromatosis coronaria.